INFORME DE TC DE TÓRAX

HALLAZGOS:
Vía aérea principal permeable. Pequeños nódulos broncocéntricos en el segmento posterior del lóbulo superior derecho, sin imágenes de condensación No se observa focos de condensación ni nódulos pulmonares mayores de 4 mm. Pequeño nódulo de 3 mm en el segmento basal anteromedial del lóbulo inferior izquierdo, sin cambios, inespecífico. Nódulo sólidos, poligonales aislados, en el segmento basal lateral derecho, lingular inferior y otros en el segmento basal anteromedial, que impresionan corresponder a un linfonodos. No se observa derrame pleural. Grandes vasos del mediastino permeables y de calibre conservado. Reservorio de quimioterapia subcutáneo pectoral derecho con catéter con extremo distal en ventrículo derecho. Corazón de tamaño normal. No se observa derrame pericárdico. A la masa mediastínica anterior en de menor tamaño que en estudio previo. La región superior que medía de 17 x 11 mm, actualmente mide de 17 x 6 mm. La región inferior está menos definida y se confunde con resto del timo. No se observa adenopatías hiliares ni axilares. Esqueleto torácico sin lesiones destructivas.

IMPRESIÓN:
Pequeños nódulos en el lóbulo superior derecho, peribronquiales, de aspecto inflamatorio. Nódulo pulmonar izquierdo sin variaciones. Disminución de tamaño del tejido de densidad partes blandas del mediastino anterior. Resto sin cambios significativos.